Tomografía computada de tórax

Hallazgos:
Tráquea y bronquios principales permeables. No se observa imágenes de condensación. Pequeñas imágenes nodulares paracisurales derechas, con el aspecto de linfonodos intrapulmonares, sin cambios. Pequeños nódulos en el lóbulo inferior derecho menores de 4 mm, sin variación con respecto a estudios previos disponibles. No han aparecido nuevos nódulos pulmonares. No se observa derrame pleural. Pericardio sin alteraciones. Corazón y vasos del mediastino de calibre y trayecto normales. No se observa linfonodos mediastínicos aumentado de tamaño. Esqueleto torácico sin lesiones de aspecto agresivo. Pequeña hernia hiatal por deslizamiento. Calcificaciones puntiformes en glándula suprarrenal derecha.

Impresión:
Control de nódulos pulmonares, sin cambios desde 2011.